INFORME DE TC DE TÓRAX

HALLAZGOS:
Granulomas calcificados en ambos lóbulos superiores. En el segmento apical del lóbulo superior derecho se observa un nódulo no calcificado de 5 mm de diámetro. Pequeño nódulo subpleural de 2 - 3 mm adyacente a la cisura menor. Opacidades nodulares subpleurales en el lóbulo superior derecho, el lóbulo inferior derecho y lóbulo inferior izquierdo. No se observan signos de compromiso intersticial. Grandes vasos de calibre normal. Ateromatosis aórtica y de arterias coronarias. Corazón aumentado de tamaño. Linfonodos hiliares y mediastínicos de tamaño normal.

IMPRESIÓN:
Pequeños nódulos y opacidades nodulares pulmonares, de aspecto tomográfico indeterminado. Ateromatosis aórtica y de arterias coronarias. Corazón aumentado de tamaño.